INFORME DE TC DE TÓRAX

HALLAZGOS:
Árbol traqueo-bronquial principales permeables Vía venosa yugular derecha con extremo distal en vena cava superior No se observan imágenes de condensación. Nódulo alargado intracisural, mide hasta 8 mm (imagen 71), sin cambios con respecto a examen previo. No han aparecido nuevos nódulos Pericardio sin alteraciones Corazón de tamaño normal Grandes vasos mediastínicos de trayecto y calibre normales. No se observa linfonodos mediastínicos aumentados de tamaño Esqueleto torácico sin lesiones traumáticas ni infiltrativas evidentes

IMPRESIÓN DIAGNÓSTICA:
Nódulo sólido pulmonar de aspecto indeterminado Examen sin hallazgos sugerente de diseminación torácica